Antecedentes: Estudio diseminación de masa retroperitoneal.
Descripción de hallazgos: Vía aérea central principal permeable. Secreciones móviles en tráquea superior. No se identifican focos de condensación ni nódulos sospechosos. Tenue retículo y vidrio esmerilado en el aspecto medial del lóbulo inferior derecho asociado a los cambios degenerativos osteofíticos de la columna dorsal, como hallazgo sin traducción patológica. Corazón de tamaño normal. Pericardio fino, sin derrame. Superficies pleurales sin alteraciones. Grandes vasos mediastínicos permeables y de trayecto conservado. Leve dilatación del arco aórtico distal que alcanza 35 mm de diámetro. Placas ateromatosas calcificadas en el cayado y algunas hipodensas en aorta descendente. Fina placa ateromatosa hipodensa en subclavia izquierda. Linfonodos mediastínicos, hiliares y axilares de tamaño normal. Esqueleto torácico sin lesiones agresivas. Imagen esclerótica en tercio proximal de la clavícula derecha, posiblemente un foco de enostosis.
Impresión diagnóstica: Estudio sin signos de diseminación de lesión retroperitoneal en estudio. Ateromatosis aórtica y de vasos supraaórticos.